Tomografía computada de tórax

Descripción de hallazgos:
Examen técnicamente adecuado, con buena opacificación de la arteria pulmonar y sus ramas. Se identifica defectos de llene hipodensos, centrales compatibles con trombo de aspecto agudo, que comprometen a derecha la arteria pulmonar para el lóbulo superior derecho con extensión hacia las ramas para los segmentos anterior, apical y posterior; en la arteria interlobar también con extensión hacia las ramas para los segmentos medial y lateral del lóbulo medio y para los segmentos basal medial, anterior, lateral y posterior del lóbulo inferior derecho y a izquierda comprometen el segmento anterior del lóbulo superior derecho, lingular superior, lingular inferior y en las ramas para los segmentos basal anteromedial y lateral del lóbulo inferior izquierdo. Tronco de la arteria pulmonar de 23 mm de diámetro. Cámaras cardiacas de tamaño conservado, con relación VD/VI < 1. Grandes vasos mediastínicos sin alteraciones. No se observan linfonodos mediastínicos aumentados de tamaño. Superficies pleurales y pericardio sin alteraciones. Árbol traqueo-bronquial principal permeable. No se observa imágenes de condensación ni nódulos mayores de 6 mm. Esqueleto torácico sin lesiones de aspecto agresivo. Espondilosis dorsal.

Impresión diagnóstica:
Tromboembolismo pulmonar de aspecto agudo, sin sobrecarga derecha. NOTA: SE NOTIFICA RESULTADO CRITICO A EU DE SALA [NOMBRE] 15:30 HRS.